Hallazgos: Reservorio de quimioterapia en región pectoral derecha, con extremo distal en vena cava superior. Tráquea y bronquios principales permeables, de calibre normal. No se observa nódulos, derrame pleural, neumotórax ni condensación. Bandas atelectásicas bibasales. No se observa linfonodos mayores de 10 mm. Corazón de tamaño normal. Sin derrame pericárdico. Grandes vasos mediastínicos de trayecto y calibre normal. Esqueleto torácico sin alteraciones. Muy pequeño nódulo hipodenso en el lóbulo tiroideo izquierdo.
Impresión diagnóstica: Estudio sin evidencia de diseminación.